TOMOGRAFÍA COMPUTADA DE TÓRAX

HALLAZGOS:
Árbol traqueo-bronquial principal permeable, con leve engrosamiento de las paredes bronquiales y algunas secreciones en el lumen de la tráquea. Pulmones adecuadamente insuflados, con micronódulos centrolobulillares, debe predominio periférico y en los lóbulos pulmonares superiores. No se observa nódulos sospechosos. Leve enfisema pulmonar paraseptal, con una bula de 29 mm en el segmento basal anteromedial del lóbulo inferior izquierdo. Superficies pleurales y pericardio sin alteraciones. Corazón de tamaño normal. Calcificaciones en arterias coronarias y de los de la válvula aórtica. Grandes vasos mediastínicos de trayecto y calibre normales. Ateromatosis calcificada aórtica. No se observa linfonodos mediastínicos aumentados de tamaño. Esqueleto torácico sin lesiones traumáticas ni infiltrativas evidentes. Espondilosis dorsal. Cálculos calcificados en el lumen vesicular.

IMPRESIÓN DIAGNÓSTICA:
Signos de bronquiolitis respiratoria, posiblemente en relación con hábito tabáquico. Leve enfisema pulmonar. Ateromatosis aortocoronaria. Colelitiasis.